Tomografía computada de tórax

Descripción de hallazgos:
Árbol traqueo-bronquial principal permeable. No se identifican imágenes de condensación. En el segmento basal posterior del lóbulo inferior izquierdo se identifica nódulo pulmonar sólido conocido, de contornos levemente espiculados, con discreto broncograma aéreo y que ha aumentado de tamaño respecto a control previo, actualmente mide 17 mm en su eje axial mayor, con un volumen estimado por método semiautomático de 1,81ml (antes de 12 mm y volumen de 1,01). No se observa otros nódulos pulmonares mayores de 3 mm. Pequeñas opacidades nodulares adyacentes a las cisuras, con el aspecto de linfonodos intrapulmonares. Grandes vasos mediastínicos de calibre y trayecto conservados. Tenues calcificaciones en el arco aórtico. Corazón de tamaño normal. No se observa derrame pericárdico. Superficies pleurales sin alteraciones. No se identifican linfonodos mediastínicos ni axilares mayores de 10 mm. Esqueleto torácico sin lesiones agresivas evidentes. Hemangioma en cuerpos vertebrales dorsales medios y lesión cistoídea en el aspecto posterior del 7º arco costal posterior izquierdo, de aspecto no agresivo. Cambios degenerativos en columna dorsal.

Impresión:
Nódulo pulmonar en lóbulo inferior izquierdo de aspecto sospechoso, que ha aumentado de tamaño. Leve ateromatosis aórtica.